HALLAZGOS: Examen técnicamente adecuado, con buena opacificación de la arteria pulmonar y sus ramas. Extenso tromboembolismo pulmonar de aspecto agudo que compromete la arteria pulmonar derecha y sus ramas segmentarias y la bifurcación de la arteria pulmonar izquierda con extensión hacia el segmento apicoposterior, lingular y segmento superior y basales del LII. Tronco de la arteria pulmonar de 26 mm de diámetro. Cámaras cardiacas de tamaño conservado, con relación VD/VI < 1. Grandes vasos mediastínicos sin alteraciones. No se observan linfonodos mediastínicos aumentados de tamaño. Superficies pleurales y pericardio sin alteraciones. Árbol traqueo-bronquial principal permeable. No se identifican imágenes de condensación ni nódulos pulmonares mayores de 5 mm. Atelectasias subsegmentarias bibasales, en lóbulo medio y língula. Esqueleto torácico sin lesiones traumáticas ni infiltrativas evidentes. Pequeña hernia hiatal por deslizamiento.
IMPRESIÓN: Tromboembolismo pulmonar agudo de ramas principales y segmentarias bilateral, sin signos de sobrecarga ventricular derecha. Hernia hiatal.